Hallazgos: Artefacto de movimiento respiratorio y metalico que deterioran la calidad de la imagen. En estas condiciones: Vía aérea principal permeable. Cánula endotraqueal bien situada. El parénquima pulmonar exhibe persiste patrón micronodular bilateral difuso compatible con tuberculosis miliar. Se han agregado algunas imágenes de condensación peri bronquiales, bilaterales, parchadas. Ha aumentado levemente el derrame pleural y la condensación-atelectasia en los lóbulos inferiores. Corazón de tamaño normal. No se observa derrame pericárdico. Grandes vasos mediastínicos de trayecto y calibre normales. Vías venosas sin cambios de posición. No se observa linfonodos mediastínicos aumentados de tamaño. Esqueleto torácico sin lesiones infiltrativas. Sonda enteral con extremo distal avanzado a abdomen. Glándula tiroides con parénquima heterogéneo.
Impresión: Aparición de algunos focos de relleno alveolar bilaterales. Leve aumento derrame pleural y aumento de la atelectasia de los lóbulos inferiores.